Descripción de hallazgos:
Vía aérea principal permeable. No se observan focos de condensación ni nódulos pulmonares mayores de 4 mm. No se observa derrame pleural. Grandes vasos del mediastino permeables, de calibre conservado. Corazón de tamaño normal. Algunos linfonodos mediastínicos subcarinales y paratraqueales superiores derechos e inferiores bilaterales de hasta 11 mm en el eje menor. Linfonodo hiliar derecho de 9 mm. Algunos linfonodos axilares izquierdos de hasta 11 mm. Calcificaciones parietales aórticas.

Impresión diagnóstica:
Linfonodos mediastínicos hiliares bilaterales levemente aumentados de tamaño.